Tomografía computada de tórax
Descripción de hallazgos: Árbol traqueo bronquial principal permeable. Leve engrosamiento parietal bronquial. Atelectasias subsegmentarias de ambos lóbulos inferiores. No se observan focos de condensación. Engrosamiento del intersticio axial y periférico asociado a múltiples opacidades bilaterales en vidrio esmerilado, sugerente de edema pulmonar. Nódulo sólido, de bordes bien definidos, de 4 mm en el segmento lateral del lóbulo medio (imagen 17). Moderado derrame pleural a derecha y leve a izquierda. Pericardio sin alteración. Corazón de tamaño normal. Grandes vasos mediastínicos de trayecto y calibre normales. Ateromatosis cálcica aortocoronaria. No se observan linfonodos mediastínicos aumentados de tamaño. Esqueleto torácico sin lesiones.
Impresión: Signos de edema pulmonar. Derrame pleural bilateral. Ateromatosis cálcica aortocoronaria. Nódulo pulmonar derecho de naturaleza indeterminada.